Hallazgos: Examen técnicamente adecuado, con buena opacificación de la arteria pulmonar y sus ramas. No se observan defectos de llene en el árbol arterial pulmonar compatibles con trombos. Tronco de la arteria pulmonar de aumentado de calibre, mide 35 mm de diámetro. Corazón aumentado de tamaño a expensas de cámaras izquierdas , con relación VD/VI < 1. Grandes vasos mediastínicos sin alteraciones. No se observan linfonodos mediastínicos aumentados de tamaño. Derrame pleural leve bilateral de mayor magnitud a derecha. Pericardio sin alteraciones. Árbol traqueo-bronquial principal permeable. Foco de vidrio esmerilado basal posterior derecho, adyacente a derrame pleural. No se identifican focos categóricos de condensación ni nódulos. Esqueleto torácico sin lesiones.
Impresión: Examen sin evidencias de tromboembolismo pulmonar. Foco de vidrio esmerilado basal posterior derecho, posiblemente en contexto inflamatorio-infecioso. Derrame pleural leve bilateral mayor a derecha. Cardiomegalia a expensas de cámaras cardiacas izquierdas. Aumento del calibre de tronco de la arteria pulmonar.